TC DE TÓRAX
HALLAZGOS: Árbol traqueo-bronquial principal permeable. No se observan imágenes de condensación ni nódulos. Superficies pleurales y pericardio sin alteraciones. Corazón de tamaño normal. Grandes vasos mediastínicos de trayecto y calibre normales. No se observan linfonodos mediastínicos aumentados de tamaño. Adenopatías axilares izquierdas, la mayor de 16 mm. Lesión de centro hipodenso y bordes mal definidos, de 27 x 26 mm en la región glandular mamaria izquierda, con lesiones satélites adyacentes de similares características y una lesión nodular de 18 mm con densidad de partes blandas en el espesor del subcutáneo hacia el aspecto inferior de la glándula. Lesiones líticas en el muro posterior de los cuerpos vertebrales T2, T9 y L1
IMPRESIÓN: Lesión mamaria izquierda compatible con neoplasia ya conocida Adenopatías axilares izquierdas. Lesiones líticas según lo descrito, sugerente de enfermedad metastásica.